Informe de TC de tórax

Descripción de hallazgos:
Vía aérea central permeable, sin lesiones. Parénquima pulmonar de volumen normal, con mínimo enfisema. Atelectasia pasiva de la región posterior de lóbulos inferiores, que revierte al adquirir en prono. Nódulo perivascular en el lóbulo inferior derecho de 5 mm (imagen 206). El nódulo descrito no ha variado, y no observo nuevos nódulos. Corazón y estructuras vasculares mediastínicas de calibre y configuración normales. No observo adenopatías mediastínicas. Buena distensión con líquido en esófago torácico. Pleura y pericardio sin alteraciones. No hay lesiones óseas destructivas.

Impresión:
Sin evidencia de diseminación torácica.